Hallazgos:
En el territorio vascular pulmonar no se observan defectos de llene. El tronco de la arteria pulmonar principal mide 22 mm. Corazón de tamaño normal. La relación VD/VI es menor de 1. Aorta y tronco supra aórtico de configuración y calibre conservado. Linfonodos mediastínicos de tamaño normal. Pequeño traqueocele derecho de 5 mm de diámetro. Parénquima pulmonar de estructura normal. Opacidades lineales basales derechas que pueden corresponder a bandas residuales o atelectasias subsegmentarias.

Impresión diagnóstica:
Control de tromboembolismo pulmonar previo. Sin evidencias de tromboembolismo pulmonar agudo o crónico actual.